Tomografía computada de tórax
Descripción de hallazgos: Árbol tráqueo-bronquial principal permeable. Tronco de la arteria pulmonar de calibre en el limite normal superior. Tronco arterial braquiocefalico derecho tortuoso. Pulmones discretamente hipoinsuflados, sin sombras de condensación ni nódulos. No se observa derrame pleural. No se observa linfonodos mediastínicos aumentados de tamaño. Corazón de tamaño normal. Pequeña hernia hiatal.